Informe de TC de tórax
Hallazgos: Tromboembolismo pulmonar masivo, comprometiendo todas las ramas de la arteria pulmonar derecha e izquierda. Tronco de la arteria pulmonar de 26 mm de diámetro. Cámaras cardiacas de tamaño aumentado, con relación VD/VI > 1. Resto de los grandes vasos mediastínicos sin alteraciones. No se observan linfonodos mediastínicos aumentados de tamaño. Derrame pleural bilateral, de severa cuantía, mayor a derecha. Árbol traqueo-bronquial principal permeable. Tubo endotraqueal monobronquial derecho. Atelectasia de los segmentos basales del lóbulo inferior derecho y atelectasia completa del lóbulo inferior izquierdo. Catéter yugular derecho, con extremo en vena cava superior.
Impresión: Tromboembolismo pulmonar masivo, comprometiendo todas las ramas de la arteria pulmonar derecha e izquierda, con signos de sobrecarga cardíaca. Intubación monobronquial derecha. Derrame pleural bilateral severo. Atelectasia basal del lóbulo inferior derecho y del lóbulo inferior izquierdo.